Hallazgos:
Vía aérea principal permeable. No se observa focos de condensación. Extenso enfisema paraseptal y centrolobulillar bilateral difuso de distribución simétrica, con algunas bulas apicales, de hasta 5 cm a derecha. Densidades irregulares en ambos vértices pulmonares de aspecto cicatricial. Nódulos pulmonares paracisurales derechos de 3 mm. Nódulo sólido de 14 mm en la periferia del segmento basal lateral del lóbulo inferior izquierdo. No se observa derrame pleural ni neumotórax. Grandes vasos mediastínicos de trayecto y calibre conservados. Corazón de tamaño normal. Linfonodos hiliares y mediastínicos de tamaño normal.

Impresión:
Nódulo pulmonar izquierdo que puede corresponder a una metástasis. Pequeños nódulos derechos de naturaleza indeterminada. Severo enfisema pulmonar.